Informe de TC de tórax
Hallazgos: Vía aérea principal permeable, con engrosamiento difuso de sus paredes. Persisten algunas bronquiectasias cilíndricas en lóbulo medio, língula y lóbulos inferiores, las que se acompañan de disminución de la densidad del parénquima y del número de las estructuras vasculares. No se observa condensaciones ni nódulos de aspecto sospechoso. Nódulo sólido de 6 mm adyacente a la cisura menor en el lóbulo inferior derecho que ha permanecido estable desde 2015 y otros pequeños nódulos no mayores de 5 mm, también estables. Atelectasia en banda en la língula. Superficie pleural lisa, sin derrame. Grandes vasos mediastínicos permeables, con leve aumento de calibre de la aorta ascendente hasta 41 mm. El tronco arteria pulmonar mide 34 mm. Corazón de tamaño conservado. Calcificaciones en arterias coronarias. No se observa derrame pericárdico. Algunos nódulos tiroideos hipodensos bilaterales. No se observa adenopatías mediastínicas. Esqueleto torácico sin lesiones de aspecto agresivo. Lesión focal insuflativa radiolúcida de márgenes bien definidos en el tercer arco costal anterior derecho, también estable desde 2015, sin reacción perióstica ni componente de partes blandas, con aspecto de displasia fibrosa. Pequeña hernia diafragmática posterior izquierda con contenido adiposo y hernia diafragmática anterior.
Impresión diagnóstica: Bronquiectasias bilaterales y signos de bronquiolitis constrictiva. Dilatación de aorta ascendente y del tronco de la arteria pulmonar. Ateromatosis aortocoronaria. Nódulos tiroideos.